TC de tórax

Descripción de hallazgos:
Tráquea y bronquios permeables, de calibre normal. Enfisema pulmonar de predominio paraseptal en los lóbulos superiores. Signos de enfermedad pulmonar intersticial caracterizado por aumento atenuación en vidrio esmerilado, densidades lineales irregulares de predominio cortical y periférico, asociado alguna bronquiectasias por tracción. Respeto subpleural en los lóbulos inferiores. Respecto de las áreas adyacentes a los senos costofrénicos. No se observan focos de condensación. Superficies pleurales normales, sin derrame. Grandes vasos mediastino de trayecto y calibre conservado. Corazón de tamaño normal. No se observan linfonodos mediastínicos e hiliares aumentados de tamaño. En no se identifican lesiones óseas. En masa suprarrenal derecha de 4,2 cm de diámetro, de contornos bien delimitados.

Impresión:
Enfisema pulmonar. Enfermedad pulmonar intersticial sin características típicas de UIP. En el diagnóstico diferencial puede mencionarse una NSIP o eventualmente o un DIP.